TOMOGRAFÍA COMPUTADA DE TÓRAX

HALLAZGOS:
Árbol traqueo-bronquial principal permeable. Volumen pulmonar impresiona disminuido. Destaca la presencia de reticulaciones subpleurales y panalización de predominio en lóbulos inferiores, asociado a bronquielectasias por tracción y tenue vidrio esmerilado. Pequeñas calcificaciones menores de 3 mm aisladas subpleurales en lóbulo inferior derechos y apicales, benignas. En el segmento superior del lóbulo inferior izquierdo se identifica nódulo sólido ovoideo de 6 mm (imagen 106). Superficies pleurales y pericardio sin alteraciones. Corazón de tamaño aumentado. Tronco de la arteria pulmonar de tamaño normal alto, mide 29 mm. Grandes vasos mediastínicos de trayecto y calibre normales. Ateromatosis aórtica. Adenopatía paratraqueal inferior derecha de 15 mm de diámetro menor. Gran hernia hiatal, con desplazamiento de casi la totalidad del estómago hacia el tórax, con rotación organoaxial. Nódulo tiroideo con calcificación gruesa en su interior de 9 mm en lóbulo tiroideo izquierdo. Importantes cambios degenerativos de la columna dorsal, así como de las articulaciones glenohumerales y esternoclaviculares, sin lesiones óseas destructivas. Nódulos de aspecto quístico renales izquierdos.

IMPRESIÓN:
Hallazgos compatibles con enfermedad pulmonar difusa fibrosante, con patrón consistente con UIP. Gran hernia hiatal. Adenopatía paratraqueal inferior derecha. Nódulo pulmonar del lóbulo inferior izquierdo, de naturaleza indeterminada. Ateromatosis aórtica. Nódulo tiroideo izquierdo.